Informe de TC de tórax
Hallazgos: Secreciones en vía aérea superior. Traqueostomía bien situada. Tráquea y bronquios principales permeables. Bronquiectasias en el lóbulo medio, sin cambios. Pulmones adecuadamente insuflados, con mayor reexpansión de lóbulo medio y lóbulo inferior derecho. Han disminuido las opacidades parenquimatosas del lóbulo inferior derecho y las atelectasias bibasales subsegmentarias. No se observa nuevos focos de condensación parenquimatosa. Engrosamiento pleural y líquido intercisural en pequeña cuantía sin cambios significativos. Leve derrame pleural bilateral, de menor cuantia. Ha disminuido el neumotórax derecho, actualmente de leve cuantía. Tubo pleural intercostal derecho con extremo distal en tercio medio del hemitórax derecho. Sonda enteral con extremo distal en tercera porción del duodeno. Engrosamiento pericárdico y líquido pericárdico, sin cambios significativos. Corazón de tamaño normal. Grandes vasos del mediastino de calibre normal. Linfonodos mediastínicos hiliares sin cambios significativos. Esqueleto torácico sin lesiones óseas destructivas.
Impresión: Reexpansión pulmonar casi completa del lóbulo inferior derecho y lóbulo medio, con disminución de las atelectasias subsegmentarias, del neumotórax derecho y de las opacidades parenquimatosas derechas. Derrame pleural bilateral de leve cuantía.